Hallazgos:
Tráquea y bronquios principales permeables. Leve engrosamiento de paredes bronquiales. Grandes vasos mediastínicos de trayecto y calibre normal. Mínimas calcificaciones aorticas. Pulmones bien insuflados, sin imágenes de condensación ni nódulos. Áreas de menor densidad del parénquima que sugieren cambios obstructivos de la vía aérea distal. No se observa derrame pleural. No se observa linfonodos mediastínicos aumentados de tamaño. Corazón de tamaño normal. No se observa derrame pericárdico. Esqueleto torácico sin lesiones infiltrativas ni traumáticas. Cambios degenerativos en la columna dorsal.

Impresión diagnóstica:
Examen sin evidencias de enfermedad pulmonar intersticial. Signos inflamatorios bronquiales.